TOMOGRAFÍA COMPUTADA DE TÓRAX

DESCRIPCIÓN DE HALLAZGOS:
Tubo traqueal en posición alta, a 76 mm de la carina. Secreciones en tráquea y bronquio fuente derecho. Múltiples focos de condensación bilaterales en todos los lóbulos pulmonares, confluentes en los segmentos basales de los lóbulos inferiores y segmento lateral del lóbulo medio, de predominio peribroncovascular. Esto se acompaña de múltiples densidades centrolobulillares en vidrio esmerilado en los lóbulos superiores y lóbulo medio. No se observa derrame pleural ni pericárdico. No se identifica linfonodos mediastínicos ni hiliares mayores de 10 mm. Grandes vasos mediastínicos de trayecto calibre normal. Corazón de tamaño normal. No se identifica lesiones óseas traumáticas ni destructivas en el esqueleto torácico. Sonda enteral con extremo en fondo gástrico. Se identifican tres catéteres venosos centrales, en el yugular izquierdo con extremo distal en vena cava superior y los yugulares derechos con extremo distal en atrio derecho. Tiroides aumentada de tamaño.

IMPRESIÓN DIAGNÓSTICA:
Neumonía multifocal, considerar neumonía por aspiración. Resto del examen sin cambios significativos